TC de tórax
Descripción de hallazgos: Se obtiene adecuado contraste de la arteria pulmonar y sus ramas, no identificándose defectos de llene sugerentes de tromboembolismo. El tronco pulmonar mide 31 mm, previo a su bifurcación. Sus ramas pulmonares se observan prominentes. Aumento del tamaño del corazón en forma global, en especial a expensas del ventrículo izquierdo. Aorta de trayecto y calibre dentro de límites normales. Árbol tráqueo-bronquial principal permeable. Engrosamiento difuso de septos y de haces peribroncovasculares, asociado a leve derrame pleural bilateral de predominio a derecha, hallazgos en contexto de edema pulmonar. Nódulo pulmonar de 3 mm. ubicado en el lóbulo medio. Dos imágenes quísticas ubicadas a nivel de la cisura mayor derecha. de 20 y 17 mm. No se observa neumotórax. No se observa linfonodos mediastínicos aumentados de tamaño.
Impresión: Examen sin evidencias de tromboembolismo pulmonar. Signos de edema intersticial de probable origen cardiogénico, asociado a leve derrame pleural bilateral mayor a derecha, con signos de hipertensión pulmonar. Cardiomegalia. Pequeño nódulo pulmonar derecho, de naturaleza indeterminada.